TC DE TÓRAX
HALLAZGOS: Vía aérea principal permeable. Parénquima pulmonar sin imágenes de condensación. Bandas atelectásicas en ambos lóbulos inferiores, lóbulo medio y língula inferior. No identifico nódulos sospechosos. Pequeño nódulo parcialmente calcificado de 2 mm en segmento posterior del lóbulo superior derecho. Opacidad nodular poligonal de 3 mm en la periferia del lóbulo medio con aspecto de linfonodo intrapulmonar (imagen 162). No se identifica derrame pleural. Corazón de tamaño normal, sin derrame pericárdico. Grandes vasos mediastínicos de trayecto y calibre normales. No se observan linfonodos mediastínicos aumentados de tamaño. No se identifica lesiones óseas traumáticas ni destructives en esqueleo torácico En segmentos visibles del abdomen se aprecian cambios postquirúrgicos de resección del segmento IV hepático con una colección hidroaérea perihepática y en lecho vesicular mal delimitada. Clips metálicos en lecho vesicular, no se identifica la vesícula.
IMPRESIÓN: Sin signos de diseminación torácica de la enfermedad de base. Cambios postquirúrgicos hepáticos y en lecho vesicular asociados a colección hidroaérea. Se sugiere estudio dirigido y control de estimarse necesario.